Hallazgos:
Se logra adecuada opacificación de la arteria pulmonar hasta sus ramas segmentarias. No se observan defectos de llene en el árbol arterial pulmonar compatibles con trombos. Tronco de la arteria pulmonar de 25 mm de diámetro. Cámaras cardiacas de tamaño conservado, con relación VD/VI < 1. Ateromatosis cálcica de vasos coronarios. Grandes vasos mediastínicos de calibre y trayecto conservado. Ateromatosis cálcica aórtica y de vasos supraaórticos. No se observan linfonodos mediastínicos mayores 10 mm. No se observa derrame pleural. Pericardio sin alteraciones. Árbol traqueo-bronquial principal permeable, con engrosamiento bronquial difuso bilateral. Pulmones sin imágenes de condensación ni nódulos sospechosos. Granulomas calcificados bilaterales. Tenue atenuación en mosaico, engrosamiento bronquial difuso e imágenes de impactaciones mucosas en la vía aérea periférica de los lóbulos inferiores, hallazgos que pueden traducir enfermedad de la vía aérea. Atelectasias biapicales con algunas calcificaciones parenquimatosas, de aspecto cicatricial. Se asocia la presencia de bronquiectasias por tracción. Banda atelectásica basal derecha. Esqueleto torácico sin lesiones infiltrativas ni destructivas evidentes. Cambios degenerativos en la columna dorsal. Pequeña hernia hiatal por deslizamiento. Contenido denso en el fondo vesicular que puede corresponder a barro biliar o microlitiasis.

Impresión:
Examen sin evidencias de tromboembolismo pulmonar. Ateromatosis aortocoronaria y de vasos supraaórticos. Bronquiectasias seculares en lóbulos superiores. Hernia hiatal.